Tomografía computada de tórax

Descripción de hallazgos:
Árbol traqueo-bronquial principal permeable. Bandas parenquimatosas de aspecto residual en ambos lóbulos inferiores, lobulo medio y língula. Enfisema pulmonar centrolobulillar moderado de distribución relativamente homogénea y algunas bulas, la mayor de 25 mm en el LSI. No se observa nódulos pulmonares sospechosos. Los nódulos descritos en examen previo con características de linfonodos no han variado. No se observan evidencia de fibrosis pulmonar Superficies pleurales y pericardio sin alteraciones. Corazón de tamaño normal. Grandes vasos mediastínicos de trayecto y calibre normales. No se observa linfonodos mediastínicos aumentados de tamaño. No se aprecia lesiones óseas traumáticas ni destructivas. Dilatación del esófago torácico, con contenido aéreo. Quistes hepáticos sin variaciones. Nodulo hipervascular en el lóbulo hepático derecho de 20 mm

Impresión:
Enfisema pulmonar centrolobulillar moderado. Pequeños nódulos pulmonares estables en tamaño. Lesi{on focal hepática hipervascular. Se sugiere estudio dirigido